Tomografía computada de tórax

Descripción de hallazgos:
Árbol traqueo-bronquial principal permeable. Pequeño traqueocele posterior derecho de 7 mm. Múltiples densidades de relleno alveolar de distribución parcheada en segmentos basales del lóbulo inferior izquierdo y basal posterior del lóbulo inferior derecho. No se observa nódulos sospechosos. Superficies pleurales sin alteraciones. Corazón de tamaño normal. Pericardio sin alteraciones. Grandes vasos mediastínicos de trayecto y calibre conservados. El tronco de la arteria pulmonar mide 20mm de diámetro. No se identifican linfonodos mediastínicos aumentados de tamaño. Esqueleto torácico sin alteraciones. Sutura metálica a nivel del esófago distal. Reservorio subcutáneo torácico izquierdo con catéter con extremo en vena cava superior.

Impresión:
Sin evidencias de diseminación de enfermedad de base. Opacidades de relleno alveolar bibasales, mayor a izquierda que pueden ser de origen inflamatorio - infeccioso o corresponder a focos de neumonia organizada. Correlacionar con antecedentes clínicos.